Informe de TC de tórax

Descripción de hallazgos:
Vía aérea principal permeable. Múltiples nódulos bilaterales, a lo menos diez a derecha y seis a izquierda, algunos de ellos presentes previamente y que han aumentado de tamaño, y otros que no eran evidentes. Los dos de mayor tamaño se ubica en el segmento basal posterior del lóbulo inferior izquierdo, están agrupados, y miden hasta 17 mm imagen 72). Leve engrosamiento del intersticio interlobulillar en la língula y en el lóbulo inferior izquierdo de contorno liso. Leve derrame pleural derecho con numerosas imágenes nodulares en las cisuras. Corazón de tamaño normal. Pericardio sin alteraciones. Grandes vasos del mediastino sin alteraciones. Como variante anatómica, la carótida izquierda nace desde el tronco braquiocefálico. No se observan adenopatías mediastínicos mayores de 10 mm. Adenopatía hiliar izquierda de leve mayor tamaño, mide 10 mm en este control. No se observa lesión ósea destructiva en el esqueleto torácico.

Impresión diagnóstica:
Numerosos nódulos pulmonares bilaterales, de mayor tamaño que en estudio previo, compatibles con implantes secundarios. Leve derrame pleural derecho asociado a numerosos nódulos pequeños, de aspecto neoplásico. Engrosamiento septal izquierdo posiblemente en contexto de linfangitis carcinomatosa. Adenopatía hiliar izquierda.